INFORME DE TC DE TÓRAX
HALLAZGOS: Examen técnicamente adecuado, con buena opacificación de la arteria pulmonar y sus ramas. No se observan defectos de llene en el árbol arterial pulmonar compatibles con trombos. Tronco de la arteria pulmonar de 26 mm de diámetro. Cámaras cardiacas de tamaño conservado, con relación VD/VI < 1. Grandes vasos mediastínicos sin alteraciones. Ateromatosis aortica. No se observan linfonodos mediastínicos aumentados de tamaño. Superficies pleurales y pericardio sin alteraciones. Tráquea y bronquios principales permeables. Pulmones poco insuflados, atelectasias subsegmentarias bibasales. No se identifican nódulos mayores de 5 mm. Ascenso del diafragma izquierdo. Espondilosis dorsal. En las imágenes de abdomen superior destaca la presencia de neumobilia.
IMPRESIÓN DIAGNÓSTICA: Examen sin evidencias de tromboembolismo pulmonar. Ascenso del diafragma izquierdo. Atelectasias subsegmentarias bibasales. Neumobilia.